TC de tórax

Hallazgos:
Árbol traqueo bronquial principal permeable. Parénquima pulmonar poco insuflado, con condensación atelectásica de los segmentos basales de ambos lóbulos inferiores. El tronco de la arteria pulmonar de calibre normal, adecuada permeabilidad hasta el nivel subsegmentario. Corazón de tamaño normal. Vía venosa central subclavia derecha con extremo distal en vena cava superior. En torno a la arteria mamaria interna derecha, en su tercio proximal se identifica una colección extraluminal de contraste, rodeada por un área hipodensa que en conjunto conforman una lesión de 1.8 cm, sugerente de pseudo aneurisma. Sonda enteral por esófago torácico, con extremo distal dirigido al abdomen. Aorta de calibre normal, con calcificaciones a nivel del arco. No observo derrame pleural ni pericárdico.

Impresión diagnóstica:
Sin evidencias de tromboembolismo pulmonar actual. Pequeño pseudo aneurisma de la mamaria interna derecha.